INFORME DE TC DE TÓRAX
HALLAZGOS: Hernia diafragmática derecha o eventración. Atelectasia del lóbulo inferior derecho. Ha disminuido la atelectasia y condensación del lóbulo inferior izquierdo. Disminución de condensación en el segmento posterior del lóbulo posterior derecho Enfisema pulmonar centrolobulillar leve. Imagen quística pulmonar derecha de 13 mm, sin cambios respecto a examen previo. Derrame pleural derecho leve. Corazón de tamaño normal. No se observa derrame pericardico. El tronco de la arteria pulmonar mide 37 mm, el resto de los grandes vasos mediastínicos de trayecto y calibre conservados. Ateromatosis calcificada en arco aórtico y aorta descendente. No se observa adenopatías mediastínicas. Esqueleto torácico sin lesiones traumáticas ni infiltrativas evidentes. Marcapasos en región pectoral izquierda con electrodos con extremos en aurícula y ventrículo derechos. Sonda enteral con extremo distal en intestino delgado.
IMPRESIÓN: Disminución del foco de condensación del lóbulo superior derecho. Disminución de la condensación y atelectasia del lóbulo inferior izquierdo. Atelectasia completa del lóbulo inferior derecho. Enfisema pulmonar. Derrame pleural leve derecho. Signos de hipertensión pulmonar. Ateromatosis calcificada aórtica.